Descripción de hallazgos: Traquea y bronquios principales permeables. Secreciones en la traquea y bronquios segmentarios para el lóbulo inferior derecho. Derrame pleural bilateral moderado. Atelectasia en ambos lóbulos inferiores, mayor a derecha, y del lóbulo medio. No se observan nódulos sospechosos. Grandes vasos mediastínicos de trayecto y calibre conservado. Linfonodos hiliares y mediastínicos de tamaño normal. Corazón de tamaño normal. Pericardio sin alteraciones. Vía venosa con extremo en vena cava superior.
Impresión: Derrame pleural bilateral. Atelectasia en ambos lóbulos inferiores y lóbulo medio